Tomografía computada de tórax

Hallazgos:
Vía aérea central principal permeable. No se identifican imágenes de condensación ni opacidades en vidrio esmerilado. No se aprecian nódulos pulmonares sospechosos. Escasas opacidades subpleurales basales, de aspecto atelectásico. Corazón de tamaño normal. Superficies pleurales y pericardio sin alteraciones. No identifico adenopatías mediastínicas. Esqueleto torácico sin lesiones agresivas. Aumento de la densidad de los cálices renales, que puede estar determinado por microlitiasis o excreción tardía de medio de contraste.

Impresión:
Estudio sin evidencia de neumonía.